TC DE TÓRAX

HALLAZGOS:
Adquisición en espiración, lo que disminuye la calidad de imagen. Vía aérea principal permeable. No se observa focos de condensación ni nódulos pulmonares de carácter sospechoso. Atelectasias bibasales. No se observa derrame pleural ni nódulos pleurales. Grandes vasos mediastínicos permeables y de calibre conservado. Corazón de tamaño normal. No se observa derrame pericárdico. No se observa adenopatías. Nódulo heterogéneo del lóbulo tiroideo derecho de 13 mm. Catéter yugular derecho con extremo distal en vena cava superior. Sonda enteral avanzada a estómago. No se observa lesiones óseas infiltrativas. Fusión parcial las vértebras dorsales quinta y sexta.

IMPRESIÓN:
Nódulo tiroideo derecho.